Tomografía computada de tórax

Hallazgos:
Tráquea y bronquios principales de calibre conservado y permeables. Aorta, tronco de arteria pulmonar y vasos supraaórticos de calibre conservado. Masa de partes blandas en el mediastino anterior que impresiona corresponder a timo. No se observan linfonodos mediastínicos aumentados de tamaño normal. Parénquima pulmonar de adecuada densidad. Se observan múltiples nódulos completamente calcificados, el mayor de ellos de 9 mm en el segmento basal medial del lóbulo inferior derecho. Pequeñas áreas en vidrio esmerilado peribronquiales en ambos lóbulos inferiores. No se observan focos de condensación, derrame pleural ni signos de fibrosis. No se observa neumotórax.

Impresión:
Nódulos calcificados bilaterales de aspecto benigno que plantan los diagnósticos diferenciales de granulomas calcificados, amiloidosis o antecedentes de neumonia por varicela Pequeñas áreas en vidrio esmerilado en ambos lóbulos inferiores de aspecto inespecífico, que pueden corresponder a un origen infeccioso.